HALLAZGOS: Tráquea permeable. El resto del árbol bronquial está parcialmente comprimido. Numerosos nódulos y masas sólidas de diferentes tamaños en ambos pulmones, que comprimen estructuras vasculares y bronquiales hiliares con mayor compromiso en las bases. Se miden cinco de estas lesiones: Basal posterior derecha: 10,7 cm. Lóbulo medio: 7.7 cm. LSD paratraqueal: 5.1 cm. (comprime la vena cava superior) Central hiliar LSI: 5.6 cm. Basal izquierda: 6.3 cm. Todas realzan con el contraste EV; las más grandes presentan áreas hipodensas compatibles con necrosis. Grandes vasos arteriales mediastínicos impresionan de trayecto y calibre normal. Dos masas pleurales con densidad de partes blandas, una a nivel de lóbulo medio que mide 45mm de diámetro y otra a nivel del segmento anterior del lóbulo superior izquierdo de 27mm. Pulmones bien insuflados, sin imágenes de condensación. Derrame pleural izquierdo asociado a un engrosamiento nodular y realce de la pleura. No se observa linfonodos mediastínicos aumentados de tamaño. Corazón de tamaño normal.
IMPRESIÓN DIAGNÓSTICA: Metástasis pulmonares y pleurales Derrame pleural izquierdo leve.